Hallazgos:
Árbol tráqueo-bronquial principal permeable. Engrosameinto del instersticio peribroncovascular y de septos interlobulillares, sugerentes de edema intersticial. Densidades focales parcheadas en vidrio esmerilado bilaterales. Atelectasias subsegmentarias en los segmentos basales de ambos lóbulos inferiores. Nódulo sólido de 5 mm en el segmento lateral del lóbulo medio. No se observa derrame pleural. No se observa linfonodos mediastínicos aumentados de tamaño. Corazón de tamaño normal. Grandes vasos mediastínicos de trayecto y calibre normales. Imagen nodular hipodensa en el lóbulo tiroideo izquierdo.

Impresión:
Opacidades en vidrio esmerilado parchadas y bilaterales. Dentro de los posibles diagnósticos diferenciales se debe considerar un origen inflamatorio-infeccioso, sin embargo no se puede descartar que correspondan a imágenes iniciales de edema alveolar. Signos de edema intersticial. Atelectasias en ambos lóbulos inferiores. Nódulo pulmonar sólido del lóbulo medio, de naturaleza indeterminada. Bocio nodular.